TC de tórax
Hallazgos: Aorta torácica elongada, de calibre conservado en todos sus segmentos, con múltiples placas ateromatosas, algunas de ellas calcificadas. Principales medidas de la aorta: Segmento Medida (mm) Anillo valvular aórtico 23 Porción sinusal 31 Unión sino-tubular 22 Aorta ascendente 25 Arco aórtico distal 21 Aorta descendente 20 Aorta infradiafragmática 19 Aorta a la altura del tronco celíaco 19 Aorta a la altura de la arteria mesentérica superior 18 Aorta a la altura de las arterias renales Aorta infrarrenal Tronco de la arteria pulmonar de 25 mm de diámetro. Corazón aumentado de tamaño de forma global. Ateromatosis coronaria Linfonodos mediastínicos de tamaño normal. No se observa derrame pleural ni pericárdico. Árbol traqueo-bronquial principal permeable. Pulmones adecuadamente insuflados, sin imágenes de condensación ni nódulos sospechosos. Esqueleto torácico sin lesiones traumáticas ni destructivas. Incidentalmente se observan cálculos en la vesícula.
Impresión: Ateromatosis de aorta y sus ramas. Cardiomegalia global. Colecistolitiasis.